TC de tórax
Hallazgos: Tráquea y bronquios principales permeables. En el parénquima pulmonar no hay nódulos sospechosos, se observa atelectasias planas en el lóbulo medio y língula, y atenuación pulmonar no homogénea, de patrón en mosaico, más evidente en lóbulos inferiores. Bronquiectasia cilíndrica de paredes gruesas del segmento medial del lóbulo medio, que contacta una masa mediastínica anterior de 3,3 cm, con calcificación puntiforme, la cual presenta amplia cavitación central. Al comparar con estudios previos disponibles (tomografías computadas del año 2006) esta masa ya estaba presente, de similar tamaño, aunque no cavitada. Linfonodos mediastínicos levemente aumentados de tamaño, pero con hilio adiposo conservado, alcanzando hasta los 8 mm de diámetro menor en ubicación paratraqueal inferior. Aorta torácica de calibre con normal con fina calcificación del arco. Arteria pulmonar aumentada de calibre, hasta 37 mm en el tronco, también hay dilatación de las ramas principales e intrapulmonares. Corazón aumentado de tamaño. No hay derrame ni calcificación del pericardio.
Impresión: Signos de hipertensión pulmonar, atenuación pulmonar en mosaico en este mismo contexto. Masa mediastínica anterior, estable desde el año 2006, la cual se ha cavitado a través de una bronquiectasia adyacente. Cardiomegalia.